INFORME DE TC DE TÓRAX
HALLAZGOS: Traquea y bronquios principales permeables, con secreciones en el árbol traqueal. En ambos pulmones se observan bronquiectasias principalmente cilíndricas y algunas varicosas, algo más destacadas en el lóbulo superior derecho y lóbulo medio. Estas bronquiectasias se asocian a impactación mucosa de la vía aérea. Aumento de densidad en vidrio esmerilado en el lóbulo superior derecho, lóbulo medio y segmento anterior del lóbulo inferior derecho. También se observa un pequeño foco en el lóbulo superior izquierdo. Pequeña condensación en el segmento medial del lóbulo medio. No se observa derrame pleural. Grandes vasos de configuración y calibre conservado. Corazón de tamaño normal. Linfonodos hiliares y mediastínicos de tamaño conservado. Glándulas suprarrenales normales.
IMPRESIÓN DIAGNÓSTICA: Bronquiectasias bilaterales asociadas a impactación mucosa de la vía aérea. Signos inflamatorios-infecciosos en el pulmón derecho.